TC de tórax

Hallazgos:
Examen técnicamente adecuado, con buena opacificación de la arteria pulmonar y sus ramas. Defectos de llenado centrales asociados a dilatación de la bifurcación para las ramas segmentarias basales anteromedial y lateral del LII, y segmentaria basal anterior del LID. Tronco de la arteria pulmonar mide 24 mm. Aorta torácica permeable y de calibre normal. Catéter venoso yugular derecho con extremo distal en vena cava superior. Corazón de tamaño normal. Pericardio fino. Superficies pleurales sin alteraciones. Vía aérea principal permeable, con imágenes sugerentes de secreciones en lumen traqueal distal. Pequeña cisura accesoria lingular. Pequeños nódulos de 2 mm, dos apicales derechos, uno sugerente de impactación mucosa (imagen 77) y otro subpleural (imagen 94), y otro en el segmento basal lateral del lóbulo inferior izquierdo (imagen 260). No se observan nódulos sospechosos. No se observan imágenes de condensación. Banda atelectásica basal a izquierda. Tampoco se identifican adenopatías mediastínicas. Disminución de la densidad hepática. Esqueleto torácico sin lesiones de aspecto agresivo.

Impresión:
Tromboembolismo pulmonar segmentario bibasal de aspecto agudo y sin signos de sobrecarga ventricular derecha. Esteatosis hepática difusa.